TC de tórax
Hallazgos: Aorta torácica de calibre y trayecto conservados en todos sus segmentos, sin signos de disección. Ateromatosis calcificada aórtica y vasos supraaórticos. Tronco de la arteria pulmonar de 25 mm de diámetro. Corazón de tamaño normal. Ateromatosis calcificada coronaria. Linfonodos mediastínicos de tamaño normal. No se observa derrame pleural ni pericárdico. Tráquea y bronquios principales permeables. No se observan imágenes de condensación ni nódulos mayores de 5 mm. Extenso enfisema centrolobulillar de predominio apical. opacidad reticulares subpleurales bilaterales de predominio basal. Esqueleto torácico sin lesiones traumáticas ni de aspecto agresivo. Quiste renales izquierdos simples.
Impresión: Examen sin evidencia de disección aórtica. Ateromatosis coronaria y aórtica Enfisema pulmonar.